ANTECEDENTES CLÍNICOS: CA pulmonar operado. Vasculitis ANCA. EPD secundaria.
HALLAZGOS: Densidades reticulares intra lobulillares corticales bilaterales con discreto predominio de las bases. Se asocian a bronquiectasias por tracción y escasas imágenes de panal. Tráquea y bronquios principales permeables. Lobectomía inferior izquierda. Ateromatosis aórtica. No se observa linfonodos mediastínicos aumentado de tamaño. Nódulo hipodenso retrotraqueal superior derecho de 17 mm , de aspecto quístico.
IMPRESIÓN DIAGNÓSTICA: Enfermedad pulmonar difusa fibrosante con patrón probable UIP. Lobectomía inferior izquierda. Pequeño nodulo mediastínico retrotraqueal de aparencia quística.